Informe de TC de tórax
Hallazgos: Árbol tráqueo bronquial principal permeable. No se observa foco de condensación. El nódulo del segmento ápico posterior del lóbulo superior izquierdo, actualmente mide 2 mm.( imagen 28), sin cambios en comparación a examen previo y el nódulo del segmento anterior del lóbulo superior izquierdo (imagen 57) ha disminuido de tamaño, previamente medía 6 mm. ahora mide 5 mm. No se observan otros nódulos. Superficies pleurales y pericárdicas sin alteraciones. Corazón de tamaño normal. Grandes vasos mediastínicos de calibre y trayecto conservado, permeables. Catéter venoso central subclavio izquierdo con su extremo distal en la vena cava superior y reservorio en el tejido celular subcutáneo del tercio superior del hemitórax izquierdo. No se observan linfonodos mediastínicos aumentados de tamaño. Esqueleto torácico sin lesiones óseas traumáticas ni destructivas.
Impresión diagnóstica: Control de Linfoma no Hodgkin, nódulo del segmento ápico posterior del lóbulo superior izquierdo sin cambios y nódulo del segmento anterior del lóbulo superior izquierdo con disminución de tamaño.